Descripción de hallazgos: Arbol tráqueo bronquial principal permeable. Placas ateromatosas en el arco aórtico y algunos vasos supraaórticos. Dos nódulos periféricos de 3 mm. no calcificados en el lóbulo superior izquierdo. Se observa al menos otros 5 nodulos pulmonares, todos ellos calcificados, el mayor en el segmento apical del lobulo superior derecho, de 1,3 cm de diámetro. Imágenes de enfisema paraseptal y centro acinar en ambos campos pulmonares con compromiso predominante en lóbulos superiores y segmentos superiores de los lóbulos inferiores. Hacia las bases pulmonares, particularmente lóbulos inferiores y lóbulo medio se observa zonas de atenuación en vidrio esmerilado, mezcladas con áreas de enfisema y algunas pequeñas imágenes quísticas de contenido aéreo. No se observa panal ni bronquioloectasias por tracción. Cámaras cardíacas de tamaño normal. Abundantes placas calcificadas en las arterias coronarias. No se observa derrame pericárdico. Ateromatosis cálcica aórtica y coronaria. Linfonodos mediastínicos paratraqueales, el mayor se ubica en situación paratraqueal inferior derecha y mide aproximadamente 8 mm en el eje menor y 20 mm en el eje mayor.
Impresión diagnóstica: Enfisema pulmonar. Si no existe un cuadro clinico sugerente de infección pulmonar, las áreas en vidrio esmerilado en las bases pueden corresponder a manifestación de enfermedad pulmonar relacionada al tabaco (neumonía descamativa). Nódulos pulmonares calcificados de aspecto benigno. Pequeños nódulos pulmonares de naturaleza indeterminada en el lóbulo superior izquierdo. Ateromatosis cálcica aórtica y coronaria.